Tomografía computada de tórax

Hallazgos:
Árbol traqueo-bronquial principal permeable, con engrosamiento difuso de las paredes bronquiales. Algunos fenómeno de impactación mucosa de la vía aérea distal. Zonas de engrosamiento pleural en región apical de ambos pulmones. Enfisema de predomino paraseptal con algunas bulas en segmentos apicales de ambos lóbulos superiores. Nódulos pulmonares centrolobulillares bilaterales, con distribución en "árbol en brote" que compromete el lóbulo medio y la língula y, en menor medida, los lóbulos inferiores. Estos se asocia a pequeños focos de relleno alveolar periféricos en lóbulo medio y língula. Nódulo de 5 mm (imagen 98) paracisural en segmento medial LM, con respecto de linfonodo intrapulmonar. Opacidad pulmonar focal de bordes parcialmente definidos en el segmento apicoposterior de lóbulo superior izquierdo de 18 mm (imagen 37). Superficies pleurales y pericardio sin alteraciones. Corazón de tamaño normal. Calcificaciones en arterias coronarias. Grandes vasos mediastínicos de trayecto y calibre normales. Calcificaciones parietales en aorta. Linfonodo hiliar derecho de 13 mm, resto de linfonodos mediastínicos de tamaño normal. Esqueleto torácico sin lesiones traumáticas ni infiltrativas evidentes. Cálculo de 4 mm en el seno renal izquierdo. Imagen focal hipodensa de 7 mm en el segmento hepático VII de aspecto quístico.

Impresión:
Pequeños focos de condensación en lóbulo medio y língula y signos de bronquiolitis infecciosa. Opacidad pulmonar focal de lóbulo superior izquierdo de naturaleza indeterminada. Se sugiere controlar en 8 semanas. Adenopatía hiliar derecha, inespecífica. Enfisema pulmonar. Ateromatosis aortocoronaria.